Informe de TC de tórax
Descripción de hallazgos: Tráquea y bronquios principales permeables. Engrosamiento difuso de paredes bronquiales, principalmente en las regiones centrales de ambos pulmones, lo que se asocia a aumento de densidad en vidrio esmerilado en los lóbulos superiores, hallazgos inespecíficos que sugieren cambios inflamatorios bronquiales y del parénquima. No se observan nódulos pulmonares ni focos de condensación. En el mediastino los grandes vasos presentan configuración y calibre conservado. Ateromatosis aórtica. Corazón de tamaño normal. No se observan linfonodos hiliares o mediastínicos aumentados de tamaño. No se observan adenopatías axilares.
Impresión: Hallazgos sugerentes de cambios inflamatorios bronquiales y en el parénquima pulmonar. No se observan hallazgos sugerentes de una enfermedad linfoproliferativa toracica. Ateromatosis aórtica.